INFORME DE TC DE TÓRAX
DESCRIPCIÓN DE HALLAZGOS: Tráquea y bronquios principales permeables, de calibre normal. Parénquima pulmonar de volumen y arquitectura conservados, no observo signos de enfermedad pulmonar intersticial. Trazas de enfisema paraseptal. Finas atelectasias subsegmentarias basales.. La adquisición en espiración no mostró atrapamiento aéreo significativo. Linfonodos epipericárdicos de menos de 10 mm supradiafragmático y retro esternal.
IMPRESIÓN: Mínimo enfisema pulmonar.